Informe de TC de tórax

Hallazgos:
Tráquea y bronquios principales permeables. Escasas secreciones traqueales. Leve engrosamiento de los casquetes apicales bilaterales de aspecto cicatricial y sin cambios. No se identifican imágenes de condensación ni nódulos pulmonares sospechosos. Superficie pleural y pericardio sin alteraciones. Grandes vasos mediastínicos de calibre y trayecto normales. Corazón de tamaño normal. Calcificaciones en vasos coronarios izquierdos. No se identifican adenopatías mediastínicas ni axilares. No se identifican lesiones óseas de carácter destructivo ni infiltrativo evidentes. Leves cambios degenerativos en columna dorsal. Signos de tiroidectomía, con calcificación en lecho tiroideo izquierdo, sin cambios.

Impresión diagnóstica:
Control Ca de tiroides operado, sin evidencias de compromiso secundario en el tórax.